TC de tórax

Descripción de hallazgos:
Arbol traqueo-bronquial principal permeable. Parénquima pulmonar sin imágenes de condensación ni nódulos. Corazón de tamaño normal. No se observa derrame pericárdico. Grandes vasos mediastínicos de trayecto y calibre normal. No se observan linfonodos mediastínicos mayores a 10 mm. No se observa derrame pleural. Esqueleto torácico sin evidencias de lesión ósea destructiva. Incidentalmente, se observa una lesión de aspecto quística en el riñón derecho.

Impresión:
Examen torácico sin hallazgos patológicos. Lesión de aspecto quística renal derecha que se sugiere estudiar en forma dirigida.